Informe de TC de tórax
Descripción de hallazgos: Examen con falta de opacificación distal de las ramas subsegmentarias de la arteria pulmonar. No se observan defectos de llene en el árbol arterial pulmonar principal ni segmentario compatibles con trombos. Tronco de la arteria pulmonar de 24 mm de diámetro. Ventrículos de tamaño conservado, con relación VD/VI < 1. Dilatación de la aurícula izquierda. Grandes vasos mediastínicos sin alteraciones. Múltiples placas calcificadas en aorta, vasos supraaórticos y coronarios. No se observan linfonodos mediastínicos aumentados de tamaño. Superficies pleurales y pericardio sin alteraciones. Árbol traqueo-bronquial principal permeable. Pulmones poco insuflados. Áreas en vidrio esmerilado y de relleno alveolar de ubicación central y periférica en lóbulos superiores, inferiores y medio. Moderado derrame pleural bilateral con densidad líquida que determina atelectasia pasiva de los segmentos basales de ambos lóbulos inferiores Pulmones adecuadamente insuflados, sin imágenes de condensación ni nódulos. Esqueleto torácico sin rasgos de fractura. Cambios degenerativos vertebrales multisegmentarios. Disminución de la densidad ósea. Catéter venoso central subclavio izquierdo con extremo distal en vena cava superior.
Impresión diagnóstica: Examen sin evidencias de tromboembolismo pulmonar. Hallazgos descritos son indeterminados para neumonía por covid-19. Derrame pleural bilateral de moderada cuantía. Dilatación de la aurícula izquierda. Ateromatosis aortocoronaria y de vasos supraaórticos.